TC DE TÓRAX
DESCRIPCIÓN DE HALLAZGOS: Sospecha de mediastinitis, absceso retrofaríngeo operado hace 48 horas, persiste febril. Última tomografía del 23 de septiembre de 2019. Hallazgos. Vía aérea principal permeable, secreciones en los bronquios fuentes. Tubo traqueal en posición alta, a 60 mm de la carina. Atelectasia parcial de los lóbulos inferiores, mayor a derecha. No se observa focos de condensación ni nódulos de carácter sospechoso. Leve enfisema pulmonar paraseptal. Ha aparecido derrame pleural bilateral moderado, mayor a derecha. Grandes vasos mediastínicos permeables. Tronco arterial pulmonar de calibre normal pero sus ramas principales están dilatadas. Calcificaciones parietales aórticas. Corazón de tamaño normal, no se observa derrame pericárdico. Calcificaciones en el lóbulo inferior derecho. Sonda enteral avanzada a abdomen. Persiste aumento de atenuación del tejido adiposo del mediastino visceral que se extiende hasta el nivel de la vena pulmonar inferior izquierda, con el cantidad líquido, mayor que en estudio previo, sin delimitarse colecciones. Aisladas burbujas de gas mediastínicas paraesofágicas izquierdas. Cambios postquirúrgicos en las partes blandas de la región cervical anterior e inferior, con leve enfisema y leve cantidad líquido. Drenaje cervical inferior izquierdo con extremo distal retroesofágico superior. Catéter central de inserción periférica derecho con extremo distal en vena cava superior. Leve cantidad de líquido libre peritoneal perihepático y en gotera parietocólica izquierda. Sin lesiones óseas de carácter agresivo. Pequeño nódulo hipodenso tiroideo derecho de 6 mm. Algunos signos de edema del tejido posos subcutáneo de la pared toracoabdominal anterior.
IMPRESIÓN: Signos tomográficos de mediastinitis descendente, sin colecciones (Tipo II B de la clasificación de Endo). Derrame pleural bilateral moderado. Ateromatosis aortocoronaria. Cambios quirúrgicos cervicales inferiores. Leve ascitis.